Antecedentes clínicos:
Clínica de congestión pulmonar más eosinofilia persistente.

Descripción de hallazgos:
Vía aérea principal permeable. Engrosamiento septal bilateral de predominio basal, asociado a opacidades reticulares y vidrio esmerilado parcheado, también de predominio periférico y basal, con distribución perilobulillar, que se acompaña de escasas bronquiolectasias por tracción en la base derecha. No se observa panal. Área de vidrio esmerilado y relleno alveolar en el segmento anterior del lóbulo superior izquierdo, otros pequeños focos de relleno alveolar periféricos en el lóbulo superior derecho y en el segmento superior del lóbulo inferior derecho. No se observa derrame pleural. Grandes vasos mediastínicos de calibre conservado. Extensas calcificaciones parietales aórticas. Corazón de tamaño normal, no se observa derrame pericárdico. Extensas calcificaciones en el territorio coronario y signos de revascularización miocárdica. Adenopatías mediastínicas retrotraqueal, prevasculares, paratraqueales superiores derechas e inferiores bilaterales, paraaórticas, subaórticas, subcarinales e hiliares bilaterales de hasta 18 mm. Sin lesiones óseas de carácter destructivo. Alambres de esternotomía continuos.

Impresión diagnóstica:
Enfermedad pulmonar intersticial difusa, con mínima fibrosis, con patrón no UIP. Entre los diagnósticos diferenciales considerar autoinmunidad y toxicidad por drogas. Adenopatías mediastínicas e hiliares. Extensa ateromatosis aortocoronaria.